Tomografía computada de tórax

Hallazgos:
Examen técnicamente adecuado, con buena opacificación de la arteria pulmonar y sus ramas. No se observa defectos de llene en el árbol arterial pulmonar que sugieran trombos. Tronco de la arteria pulmonar de 20 mm de diámetro. Cámaras cardiacas de tamaño conservado, con relación VD/VI < 1. Grandes vasos mediastínicos sin alteraciones. No se observa linfonodos mediastínicos ni hiliares pulmonares aumentados de tamaño. No hay signos de derrame pleural ni pericárdico. Árbol traqueo-bronquial principal permeable, con leve engrosamiento de las paredes bronquiales. Pulmones sin imágenes de condensación ni nódulos mayores de 5 mm. Algunos pequeños nódulos pulmonares bilaterales calcificados, benignos. Leve engrosamiento pleuropulmonar apical bilateral de aspecto cicatricial. Esqueleto torácico sin lesiones destructivas ni infiltrativas evidentes. Escoliosis dorsal de convexidad derecha.

Impresión:
Examen sin evidencias de tromboembolismo pulmonar.